Tomografía computada de tórax
Descripción de hallazgos: Vía aérea principal permeable. No se observa focos de condensación. Leve enfisema paraseptal y centrolobulillar. Engrosamiento del intersticio axial y periférico bilateral de predominio hacia las bases. No se observa nódulos pulmonares sospechosos. Derrame pleural bilateral leve. Aumento de calibre del tronco de la arteria pulmonar hasta 32 mm. Calcificaciones parietales de la aorta y de los troncos supraaórticos. Corazón de tamaño normal. Calcificaciones coronarias. No se observa derrame pericárdico. Linfonodos mediastínicos e hiliares de hasta 10 mm, algunos calcificados en el hilio derecho. Signos de daño hepático crónico asociado a severa cantidad de líquido libre peritoneal. Aumento de densidad del tejido adiposo subcutáneo en pared toracoabdominal compatible con edema. Algunas imágenes cistoídeas en la porción articular del tercio medio de las clavículas, de aspecto degenerativo.
Impresión: Signos de edema pulmonar. Leve derrame pleural bilateral. Leve enfisema pulmonar. Dilatación del tronco de la arteria pulmonar. Ateromatosis aortocoronaria y de troncos supraaórticos. Signos de daño hepático crónico asociado a ascitis severa.